TC de tórax
Descripción de hallazgos: Examen artefactuado con movimiento respiratorio y cardíaco, tomado en espiración, con opacificación subóptima de la arteria pulmonar y sus ramas. Dilatación y trombos en ramas para segmentos apical y basal posterior del lóbulo inferior derecho. Tronco de la arteria pulmonar de 32 mm de diámetro. Cámaras cardiacas de tamaño conservado, con relación VD/VI < 1. No se observa derrame pericárdico. Restantes vasos mediastínicos sin alteraciones. No se observa linfonodos mediastínicos aumentados de tamaño. Derrame pleural bilateral, a derecha de cuantía leve, con leve realce de las hojas pleurales, sin variación respecto a estudio anterior y a izquierda de cuantía mínima. Árbol traqueo-bronquial principal permeable. Pulmones hipoinsuflados, sin imágenes de condensación ni nódulos. Persiste atelectasia posterior basal derecha, mientras que ha izquierda se observa la opacidad atelectásica de menor tamaño. Neumotórax derecho impresiona aumentado de cuantía, observándose actualmente moderado. No se observa colecciones líquidas. Linfonodos mediastínicos derechos de hasta 11 mm, sin cambios Esqueleto torácico sin lesiones. Enfisema de partes blandas de pared torácica derecha de mucha menor cuantía. Actualmente sólo se observa un tubo de pleurostomía con extremo distal en la cisura menor. Sonda enteral avanzada hacia abdomen. Catéter venoso central yugular derecho con extremo distal en vena cava superior.
Impresión diagnóstica: Tromboembolismo pulmonar segmentario derecho del lóbulo inferior de aspecto reciente. Leve dilatación del tronco de la arteria pulmonar. Derrame pleural derecho asociado a atelectasia basal ipsilateral sin cambios. Derrame pleural izquierdo laminar y atelectasia izquierda actualmente de menor tamaño. Neumotórax derecho de moderada cuantía, mayor que en examen previo.